Informe de TC de tórax

Hallazgos:
Vía aérea central permeable. No se observa focos de condensación ni nódulos pulmonares. Superficies pleurales y pericardio sin alteraciones. Corazón con leve dilatación de las cámaras derechas. Grandes vasos mediastínicos de trayecto y calibre normales. Tronco de la arteria pulmonar de 25 mm de diámetro. No se observa linfonodos mediastínicos aumentados de tamaño. Esqueleto torácico sin lesiones destructivas evidentes. Pequeña hernia hiatal deslizamiento.

Impresión diagnóstica:
Sin evidencia de diseminación en el tórax de primario conocido. Hernia hiatal.